TC de tórax

Hallazgos:
Árbol traqueo-bronquial principal permeable. Aumento de grosor difuso de las paredes bronquiales y escasas imagenes de impactación mucosa bronquial. Tenues densidades centrolobulillares, predominantes en lobulos superiores, sugerentes de bronquiolitis respiratoria. Pequeños nódulos menores de 3 mm en el lóbulo superior derecho, lóbulo inferior derecho y lóbulo superior izquierdo (imágenes 133, 187, 114). Atelectasia del lobulo medio, con focos de condensación. El bronquio lobar se observa permeable, pero disminuido de calibre. Corazón de tamaño normal. Leve derrame pericárdico. Grandes vasos mediastínicos de trayecto y calibre normales. Placas ateromatosas calcificadas en aorta, y plano valvular aórtico. No se observan linfonodos mediastínicos aumentados de tamaño. Tiroides aumentado de tamaño, con extensión al mediastino y con algunos nódulos hipodensos, el de mayor tamaño de aproximadamente 30 mm. Esqueleto torácico sin evidencia lesiones traumáticas ni destructivas. Cambios degenerativos multisegmentarios. En las partes visibles del abdomen se observa cálculo vesicular parcialmente calcificado y tumor ovalado en el cuerpo del páncreas.

Impresión diagnóstica:
Pequeños nódulos pulmonares inespecíficos. Densidades centrolobulillares compatibles con bronquiolitis respiratoria asociada a hábito tabáquico. Atelectasia y condensación del lóbulo medio. Leve derrame pericárdico. Ateromatosis aórtica. Bocio intratorácico.